INFORME DE TC DE TÓRAX

HALLAZGOS:
Árbol tráqueo-bronquial principal permeable. Pulmones bien insuflados, sin imágenes de condensación ni nódulos mayores de 3 mm. No se observa derrame pleural. No se observa linfonodos mediastínicos aumentados de tamaño. Grandes vasos mediastínicos de trayecto y calibre normal. La aorta ascendente mide 20 mm, la descendente mide 16 mm. El tronco de la arteria pulmonar mide 18 mm. Corazón de tamaño normal. No se observan masas ni procesos expansivos en las regiones del opérculo. Con las extremidades superiores extendidas sobre la cabeza no hay evidencias de obstrucción vascular.

IMPRESIÓN DIAGNÓSTICA:
Examen sin hallazgos patológicos.